TC de tórax

Hallazgos:
Árbol traqueo-bronquial principal permeable, con algunas pequeñas imágenes en tráquea y bronquio principal derecho sugerentes de secreciones. Pulmones adecuadamente insuflados, sin focos de condensación. Atelectasias subsegmentarias bibasales de predominio a izquierda. Nódulo de 4 mm en el lóbulo superior izquierdo (imagen 205). No se identifican nódulos mayores de 4 mm. Superficies pleurales y pericardio sin alteraciones. Corazón de tamaño normal. Grandes vasos mediastínicos de trayecto normales. El tronco de la arteria pulmonar mide 31 mm de calibre. Tenue ateromatosis aórtica. No se observan linfonodos mediastínicos aumentados de tamaño. Cúpula diafragmática izquierda 65 mm más craneal en relación a la contralateral, sin identificarse defectos de continuidad diafragmáticos. No se aprecian lesiones traumáticas o infiltrativas del esqueleto torácico.

Impresión diagnóstica:
Atelectasias subsegmentarias bibasales de predominio a izquierda. Pequeño nódulo pulmonar del lóbulo superior izquierdo de 4 mm, de naturaleza indeterminada. Aumento de calibre del tronco de la arteria pulmonar que puede estar el contexto de hipertensión pulmonar. Ascenso diafragmático izquierdo.